Tomografía computada de tórax
Hallazgos: Árbol traqueo bronquial principal permeable. No se evidencian imágenes de condensación ni nódulos. Superficie pleural sin alteraciones. Pericardio sin alteraciones. Silueta de tamaño normal. Grandes vasos mediastínicos de trayecto y calibre conservado. El tronco de la arteria pulmonar mide 24 mm, la raíz de la aorta mide 30 mm. No se observan linfonodos aumentados de tamaño.
Impresión: Sin hallazgos patológicos en relación a su cuadro de base.